Informe de TC de tórax

Hallazgos:
Árbol traqueo-bronquial principal permeable. Parénquima pulmonar sin imágenes de condensación. Pequeño nódulo en el segmento anterior del LSI, de 4 mm (imagen 125) de tamaño similar a examen previo. No se observa derrame pleural. Corazón de tamaño normal. Grandes vasos mediastínicos de trayecto y calibre normales No se observan linfonodos mediastínicos aumentados de tamaño. Pequeño nódulo tiroideo izquierdo de 5 mm, sin cambios. Esqueleto torácico sin lesiones destructivas. Reservorio de quimioterapia dentro de tejido subcutáneo sobre pectoral izquierdo, con extremo distal en vena cava superior.

Impresión:
Pequeño nódulo pulmonar izquierdo sin cambios significativos respecto a examen previo.